INFORME DE TC DE TÓRAX
HALLAZGOS: Tráquea y bronquios permeables, de calibre conservado. En el segmento superior del LII persiste la lesión cavitada, comunicada con la vía aérea, sin cambios significativos al comparar con estudio anterior. No se ha agregado focos de condensación, nódulos u otros cambios inflamatorios en el parénquima. No se observa derrame pleural. Grandes vasos del mediastino de trayecto y calibre conservado. Corazón de tamaño normal. Leve cantidad de líquido pericárdico. No se observan linfonodos hiliares o mediastínicos aumentados de tamaño. Catéter venoso subclavio con extremo en aurícula derecha.
IMPRESIÓN: Lesión cavitada en el LII, sin cambios significativos. Leve derrame pericárdico.